Informe de TC de tórax

Hallazgos:
Examen técnicamente adecuado, con buena opacificación de la arteria pulmonar y sus ramas. No se observan defectos de llene en el árbol arterial pulmonar compatibles con trombos. Tronco de la arteria pulmonar de 26 mm de diámetro. Aorta torácica de calibre normal. Cámaras cardiacas de tamaño conservado, con relación VD/VI < 1. Grandes vasos mediastínicos sin alteraciones. No se observan linfonodos mediastínicos aumentados de tamaño. Superficies pleurales y pericardio sin alteraciones. Árbol traqueo-bronquial principal permeable. Se han resuelto completamente los focos neumónicos en vidrio esmerilado visibles en TC previa. No se observa nódulos sospechosos. Esqueleto torácico sin lesiones de aspecto agresivo. Disminución de la densidad hepática.

Impresión:
Sin evidencias de tromboembolismo pulmonar. Resolución completa de los focos neumónicos visibles previamente. Esteatosis hepática.